TC de tórax

Descripción de hallazgos:
Árbol traqueo-bronquial principal permeable. Paredes bronquiales levemente engrosadas. Algunas áreas de vidrio esmerilado en mosaico, que se acentúan levemente en espiración. En el parénquima pulmonar se aprecia bandas atelectásicas de aspecto cicatricial en el LM y língula, asociada a leve dilatación bronquial. Opacidades nodulares centrolobulillares con morfología de árbol en brote de predominio en el segmento basal posterior del LID. Superficie pleural y pericardio sin alteraciones. Corazón de tamaño aumentado a expensas del ventrículo izquierdo, con dilatación aneurismática apical. Secuelas de infarto. Stent en arteria descendente anterior. Grandes vasos mediastínicos de trayecto y calibre conservado. Marcapasos en el hemitórax superior derecho con electrodo con extremo en ventrículo derecho. Un segundo electrodo, no unido al marcapasos, que transcurre desde la región torácica superior izquierda hasta el ventrículo derecho. Linfonodos mediastínicos de tamaño conservado. Múltiples lesiones óseas escleróticas en el esqueleto óseo evaluado, con aspecto implantes secundarios, de similar tamaño y extensión. Nódulo mamario derecho en el cuadrante súperomedial, sin cambios, mide 22 mm.

Impresión diagnóstica:
Signos inflamatorios bronquiales bilaterales y de bronquiolitis infecciosa de predominio basal derecho. Metástasis óseas conocidas, estables. Nódulo mamario, sin cambios.